Tomografía computada de tórax
Descripción de hallazgos: En hemitórax izquierdo, se observa una masa que ocupa gran parte de este hemitórax de 14,4 x 11,1 x 10,2 cm, heterogénea con el uso de contraste endovenoso, que se asocia a atelectasia completa del pulmón izquierdo, el que se observa en gran parte hipodenso. Los bronquios del pulmón izquierdo impresionan ocupados con broncograma mucoso. Discreto derrame pleural izquierdo. Leve derrame pleural derecho. Leve condensación subpleural en el lóbulo medio y lóbulo inferior derecho. En el lóbulo superior derecho y segmento superior del lóbulo inferior se observan áreas de aumento de densidad en vidrio esmerilado de distribución peribronquial. Nódulo de 4 mm en el lóbulo superior derecho y otro de 5 mm en el segmento medial del lóbulo inferior. Grandes vasos y corazón de aspecto normal. Adenopatías en la ventana aortopulmonar y mediastino superior de hasta 1,4 cm de diámetro. Masa de partes blandas que rodea la 7° costilla derecha, asociado a alteración de la estructura cortical. Masa de partes blandas esternal inferior, con destrucción ósea de 6,4 x 5,7 cm. Masa de la pared torácica izquierda en relación a la 5° costilla en su región anterior de 8,4 x 5,9 cm, también asociado a destrucción costal.
Impresión diagnóstica: Ca testicular. Gran masa en hemitórax izquierdo de aspecto metastásico. Adenopatías mediastínicas. Leve derrame pleural derecho. Masa de la pared torácica, compatible con implantes secundarios. Dos pequeños nódulos pulmonares derechos. Focos de aumento de densidad en vidrio esmerilado visible en el pulmón derecho que pueden corresponder a foco de neumonia organizada o un compromiso infeccioso subyacente.